Tomografía computada de tórax
Hallazgos: Tráquea y bronquios permeables. Engrosamiento bronquial bilateral. Enfisema centrolobulillar y paraseptal. No se observan nódulos pulmonares ni focos de condensación. Grandes vasos de configuración normal. Corazón de tamaño normal. Aumento de tamaño de linfonodos mediastínicos superiores al comparar con estudio previo. Aparición de adenopatía en la cadena mamaria izquierda de 6 mm. Adenopatía axilar izquierda de 13 mm y otra de 9 mm.
Impresión diagnóstica: Engrosamiento bronquial difuso bilateral. Aparición de adenopatías mediastínicas superiores en la cadena mamaria izquierda y axilares izquierda.